Informe de TC de tórax
Descripción de hallazgos: Árbol traqueo bronquial principal permeable. Tubo traqueal con extremo distal de 38 mm de la carina. No se observa focos de condensación ni nódulos sospechosos. Atelectasias bibasales. Leve derrame pleural bilateral. No se observa derrame pericárdico. Corazón de tamaño normal. Grandes vasos mediastínicos de trayecto y calibre normales. No se observa linfonodos mediastínicos aumentados de tamaño. Esqueleto torácico sin lesiones traumáticas ni destructivas. Catéteres venosos yugulares derechos con extremos distales en la confluencia yugulo-subclavia y vena cava superior. Sonda enteral con extremo distal del estómago.
Impresión: Leve derrame pleural bilateral. Atelectasias bibasales.